TC de tórax

Hallazgos:
Examen técnicamente limitado parcialmente por artefacto de movimiento respiratorio. Árbol traqueo-bronquial principal permeable. No se observan focos de condensación ni nódulos mayores a 5 mm. Leve cantidad de enfisema centrolobulillar y paraseptal. Corazón de tamaño normal. Aorta descendente, cayado y segmento proximales de ambas carótidas comunes y subclavia izquierda con placas de ateroma hipodensas que no determinan estenosis significativa linfonodos hiliares y mediastínicos de tamaño normal. Nódulos mamarios bilaterales, el mayor izquierdo de 10 mm. Pequeño nódulo hipodenso tiroideo izquierdo de 4 mm. Esqueleto torácico con cambios degenerativos multisegmentarios.

Impresión:
Leve enfisema pulmonar. Nódulos mamarios bilaterales. Ateromatosis aórtica y de vasos supraaórticos.